TC de tórax

Hallazgos:
Árbol tráqueo-bronquial principal permeable. Grandes vasos mediastínicos de trayecto y calibre normal. Pulmones bien insuflados presentan un patrón de engrosamiento del intersticio intralobulillar de predominio periférico y basal asociado a algunas bronquiolectasias de tracción y engrosamiento septal. Nódulo calcificado de 3 mm en segmento anterior del LSD. No se observa derrame pleural. No se observa linfonodos mediastínicos aumentados de tamaño. Corazón de tamaño normal.

Impresión diagnóstica:
Examen sin evidencias de compromiso toracico secundario a su enfermedad neoplasica. Los hallazgos descritos son compatibles con enfermedad pulmonar difusa, de patrón no UIP.